Informe de TC de tórax

Descripción de hallazgos:
Árbol traqueo-bronquial principal permeable. Disminución de volumen del LSD, con cambios postquirúrgicos en relación al segmento posterior. Bandas densas cicatriciales que determinan bronquiectasias por tracción en el segmento superior del LID. No se observan nódulos sospechosos. Superficies pleurales y pericardio sin alteraciones. Corazón de tamaño normal. Grandes vasos mediastínicos de trayecto y calibre normales. No se observan linfonodos mediastínicos aumentados de tamaño. Esqueleto torácico sin lesiones traumáticas ni infiltrativas evidentes.

Impresión:
Examen sin evidencias de diseminación intratorácica. Cambios postquirúrgicos en LSD. .